TOMOGRAFÍA COMPUTADA DE TÓRAX
DESCRIPCIÓN DE HALLAZGOS: Tráquea y bronquios principales permeables. No se identifican focos de condensación ni nódulos pulmonares. Enfisema paraseptal y centrolobulillar leve. Pequeñas densidades reticulares corticales inespecificas en el segmento anterior del LSD. No se observa derrame pleural ni pericárdico. Corazón de tamaño normal. Grandes vasos mediastínicos permeables y de calibre conservado. Ateromatosis aórtica. No se observan linfonodos mediastínicos, hiliares ni axilares aumentados de tamaño. Glándula tiroides aumentada de tamaño. No se observan lesiones óseas traumáticas ni infiltrativas.
IMPRESIÓN: Enfisema pulmonar leve. Ateromatosis aórtica.